Informe de TC de tórax
Descripción de hallazgos: Se logra adecuado contraste a nivel de arteria pulmonar y ramas segmentarias. No se observan defectos de llene sugerentes de trombos. Dilatacion de la arteria pulmonar a nivel de la bifurcación, mide 32 mm. Corazon aumentado de tamaño a expensas del ventrículo derecho, presenta una vena cava superior izquierda persistente con drenaje hacia el seno coronario y vena hemiazigos dilatada. No se observa la vena innominada. Restantes grandes vasos mediastínicos de trayecto y calibre normal. Árbol tráqueo-bronquial principal permeable. Pulmones hipoinsuflados, sin imágenes de condensación ni nódulos sospechosos. Fenómenos hipoventilatorios bibasales, mayores a izquierda. No se observa derrame pleural. No se observa linfonodos mediastínicos aumentados de tamaño.
Impresión diagnóstica: Examen negativo para tromboembolismo pulmonar. Dilatación del tronco de la arteria pulmonar y del ventrículo derecho asociado a vena cava superior izquierda persistente.